TC de tórax

Hallazgos:
Árbol traqueo-bronquial principal permeable. Dilatación bronquial en ambos lóbulos inferiores. Opacidades en vidrio esmerilado de distribución predominantemente periférica que comprometen todos los lóbulos pulmonares y se asocia a focos de condensación en el segmento posterior del LSD, segmento lingular inferior y segmentos superiores y basales posteriores de ambos lóbulos inferiores. No se observan nódulos pulmonares sospechosos. Derrame pleural laminar bilateral. Superficies pleurales y pericardio sin alteraciones. Corazón de tamaño normal, sin derrame pericárdico. Ateromatosis coronaria. Grandes vasos mediastínicos de trayecto y calibre normales. Ateromatosis calcificada del arco aórtico. No se observan linfonodos mediastínicos aumentados de tamaño. Esqueleto torácico sin lesiones de aspecto agresivo. Leve cantidad de líquido peritoneal.

Impresión:
Hallazgos altamente sugerentes de neumonía por COVID 19. Derrame pleural laminar bilateral. Ateromatosis aortocoronaria. Ascitis leve.